TC de tórax

Hallazgos:
Cánula de traqueostomía bien situada. Engrosamiento de la pared de la tráquea y bronquios principales que compromete las paredes antero laterales, con respeto de su pared posterior, de leve mayor cuantía que en examen previo. El volumen de la tráquea mide aproximadamente 7 mm y en estudio en espiración disminuye su calibre hasta 3 mm. En las imágenes en espiración los bronquios principales presentan colapso completo. Bronquios lobares y segmentarios permeables, sin variaciones. En el parénquima pulmonar se advierte atropamiento aéreo global del pulmón izquierdo. Han disminuido parcialmente los fenómenos de impactación mucosa del segmento basal posterior del lóbulo inferior izquierdo. No se observa imágenes de condensación. No se observa neumotórax ni derrame pleural. Nódulos pulmonares múltiples calcificados en el lóbulo inferior izquierdo. Aorta de calibre normal. Corazón de tamaño normal. No se observa linfonodos mediastínicos mayores de 10 mm. Catéter venoso yugular derecho con extremo en vena cava superior. Sonda enteral con extremo infradiafragmático.

Impresión diagnóstica:
Engrosamiento parietal de tráquea y bronquios principales, de leve mayor cuantía que en examen previo. Hallazgos compatibles con tráqueo-broncomalacia. Resto sin variaciones significativas.